Hallazgos:
Árbol traqueo-bronquial principal permeable. No se observan imágenes de condensación ni nódulos. Discretas opacidades subpleurales en vidrio esmerilado subpleural en posición declive de ambas bases pulmonares. Superficies pleurales y pericardio sin alteraciones. Corazón de tamaño normal. Grandes vasos mediastínicos de trayecto y calibre normales. Leve ateromatosis calcificada de la aorta descendente. No se observan linfonodos mediastínicos aumentados de tamaño. Resalte de la cortical del arco lateral de la novena costilla derecha compatible con fractura. Fractura de los arcos costales de la tercera y cuarta costillas izquierdas con reacción perióstica adyacente. Discreto hundimiento Fragmentos óseos adyacentes a la apófisis espinosa de T3, T4 y T5 que corresponden a osificaciones del ligamento supraespinoso. Luxofractura glenohumeral izquierda.

Impresión diagnóstica:
Hallazgos compatibles con fractura no deplazada de la novena costilla derecha. Fracturas costales izquierdas de aspecto no reciente. Tenues opacidades en vidrio esmerilado subpleurales bilaterales, pueden corresponder a fenómenos de hipoinsuflaciòn, impresiona menos probables que estén en contexto de focos de contusión pulmonar. Se sugiere controlar. Luxofractura glenohumeral izquierda.